TC DE TÓRAX
HALLAZGOS: Tráquea con morfología en la vaina de sable, bronquios permeables permeables. Valoración del parénquima pulmonar limitada por artefacto de movimiento respiratorio, en éstas condiciones no se reconoce nódulos o masas pulmonares sospechosos, atelectasias subsegmentarias en ambas bases pulmonares. Adenopatías mediastínicas paratraqueales derechas, en compartimentos subcarina, en la cadena mamaria interna derecha, y epipericárdica derecha, de hasta 18 mm, no confluentes. Bocio difuso, con nódulo calcificado en lóbulo tiroideo derecho. No se demostró lesiones óseas destructivas de esqueleto torácico. Derrame pericárdico laminar. Corazón y grandes vasos mediastino de calibre y trayecto conservado, moderada calcificación del arco aórtico y arterias coronarias.
IMPRESIÓN: Adenopatías mediastínicas, en cadena mamaria interna y epipericárdica, lo que sugieren cuadro linfoproliferativo. Ateromatosis cálcica aortocoronaria. Derrame pericárdico laminar.